Informe de TC de tórax
Hallazgos: Se observa una prótesis de aorta ascendente, que parte del cayado aórtico. Luego de la inyección de contraste no se visualizan signos de sangramiento activo o rotura aórtica. Hay leve a moderada cantidad de líquido periaórtico que en la fase tardía demuestra captación periférica de contraste, a modo de una colección. No se puede definir si esto corresponde a la evolución de un sangramiento periaórtico o bien una colección de otra naturaleza. También en la región inferior se observa una colección adyacente al pericardio que mide 3,3 x 1,9 cm que también muestra captación parietal periférica. Leve derrame pericárdico. La aorta descendente muestra un flap de disección que se extiende hasta la aorta abdominal incluyendo las arterias iliacas. El lumen verdadero está muy reducido de amplitud. La aorta descendente proximal presenta un diámetro máximo de 4,6 cm. Previamente medía 4,2. Los grandes vasos supraaórticos se observan permeables. La arteria mesentérica superior y tronco celiaco nacen del lumen falso. Las arterias renales muestran disección proximal y flujo principalmente a través del lumen falso. Derrame pleural bilateral leve a moderado asociado a condensación probablemente atelectásica pulmonar adyacente. No se observan otros focos de relleno alveolar. Tráquea y bronquios principales permeables.
Impresión diagnóstica: Disección aórtica tipo A operada. Colección periprotésica y en la base del tórax adyacente al pericardio. Leve derrame pericárdico. Derrame pleural bilateral asociado a condensación adyacente. Dilatación de aorta descendente que ha aumentado 4 mm de diámetro al comparar con estudio pre operatorio.